Hallazgos:
Tráquea y bronquios principales permeables. Parénquima pulmonar de estructura normal sin condensación ni nódulos pulmonares mayores a 3 mm. Bandas atelectásicas basales bilaterales. No se observa derrame pleural. Grandes vasos de calibre y de trayecto normal. La aorta ascendente mide 32 mm. y la descendente 23 mm. El tronco de la arteria pulmonar mide 28 mm. Corazón de tamaño normal. Pericardio sin alteraciones. Aorta torácica con placas de ateroma calcificadas en su pared. Linfonodos mediastínicos, hiliares y parietales normales. Esqueleto torácico sin alteraciones.

Impresión:
Sin hallazgos sugerentes de diseminación secundaria en el tórax. Ateromatosis aórtica.